Tomografía computada de tórax

Hallazgos:
Árbol traqueobronquial principal permeable. No han aparecido nódulos pulmonares de carácter sospechoso. No se observa focos de condensación. Superficies pleurales y pericardio sin alteraciones. Corazón de tamaño normal. Grandes vasos mediastínicos de calibre y trayecto normales. Calcificaciones en la arteria coronaria izquierda. Linfonodos mediastínicos de tamaño normal. Esqueleto torácico sin lesiones traumáticas ni infiltrativas evidentes. Se ha retirado el reservorio de quimioterapia en la región pectoral derecha y su catéter.

Impresión:
Examen sin evidencias de diseminación en el tórax. Ateromatosis coronaria.